Hallazgos:
Árbol tráqueo-bronquial principal permeable. Grandes vasos mediastínicos de trayecto y calibre normales. Aorta ascendente mide 32 mm, y su porción descendente mide 25 mm. El tronco de la arteria pulmonar mide 27 mm. Pulmones sin imágenes de condensación. Múltiples nódulos sólidos bilaterales, de bordes irregulares, algunos espiculados, asociados a algunos engrosamientos septales irregulares. Los mayores miden: 17 mm en segmento basal anterior de LID 17 mm en segmento lingular inferior 23 mm. en segmento basal posterior de LII. Adenopatía hiliares bilaterales de estructura heterogénea, midiendo hasta 17 x 31 mm en situación parahiliar derecha y 16 x 17 mm parahiliar izquierda. No se observa derrame pleural. Engrosamiento pleural en el LSD. No se observa linfonodos mediastínicos aumentados de tamaño. Corazón de tamaño normal.

Impresión diagnóstica:
Nódulos pulmonares sólidos bilaterales compatibles con metástasis. Adenopatías hiliares bilaterales por compromiso neoplásico secundario.